Hallazgos:
Vía aérea central permeable. Engrosamiento difuso de las paredes bronquiales. Engrosamiento septal liso bilateral de predominio superior, asociado a vidrio esmerilado difuso. pequeños focos de condensación periféricos anterior del lóbulo superior derecho Atelectasia completa del lóbulo medio y parcial del lóbulo inferior derecho. Atelectasias subsegmentarias del LSD y língula. Severo derrame pleural derecho de densidad líquida. Cardiomegalia global de predominio atrioventricular izquierdo. Calcificaciones coronarias. Leve derrame pericárdico. Dilatación de la aorta ascendente de hasta 39 mm. Tronco de la arteria pulmonar mide 30 mm. Aorta y vasos supraaórticos elongados y con placas cálcicas parietales. No se observan adenopatías mediastínicas. Cambios postquirúrgicos de by-pass gástrico. Moderada ascitis. Lesión quística del polo superior del riñón izquierdo actualmente espontáneamente densa. No se observa lesiones óseas de aspecto agresivo.

Impresión:
Sobrecarga cardíaca de predominio izquierdo con signos de edema pulmonar, asociados a severo derrame pleural derecho. Hallazgos pulmonares atípicos para neumonía por COVID-19. Atelectasia completa del lóbulo medio y parcial del lóbulo inferior derecho. Ateromatosis aortocoronaria y supraaórtica. Leve derrame pericárdico. Leve dilatación del tronco de la arteria pulmonar y de la aorta ascendente. Moderada ascitis. Lesión quística del polo superior renal izquierdo actualmente de aspecto hemorrágico.